HALLAZGOS:
Árbol traqueo-bronquial principal permeable. Tubo traqueal con su extremo distal a 35 mm de la carina. Abundantes secreciones en la vía aérea proximal a la traqueostomía. Bronquiectasias cilíndricas en los segmentos basal posterior y basal lateral del lóbulo inferior izquierdo. Condensación periférica en el segmento basal posterior izquierdo. No se observa nódulos mayores de 4 mm Mínimo derrame pleural izquierdo. Pericardio sin alteraciones. Corazón de tamaño normal. Grandes vasos mediastínicos de trayecto y calibre normales. No se observa linfonodos mediastínicos mayores de 10 mm. Esqueleto torácico sin lesiones traumáticas ni infiltrativas evidentes. Nódulo tiroideo a izquierda de 7 mm.

IMPRESIÓN:
Condensación basal izquierda. Mínimo derrame pleural izquierdo. Bronquiectasias basales izquierdas. Nódulo tiroideo izquierdo.